Tomografía computada de tórax

Descripción de hallazgos:
Menor densidad de contraste a través de la arteria pulmonar y sus ramas, en estas condiciones no se observan defectos de llene categóricos en el árbol arterial pulmonar principal ni en ramas segmentarias compatibles con trombos. Tronco de la arteria pulmonar de 17 mm de diámetro. Cámaras cardiacas de tamaño conservado, con relación VD/VI < 1. Grandes vasos mediastínicos sin alteraciones. No se observan linfonodos mediastínicos aumentados de tamaño. Moderado derrame pleural, mayor a izquierda. Atelectasia subsegmentarias bibasales, atelectasia parcial del segmento superior, anteromedial y posterior del lóbulo inferior izquierdo Árbol traqueo-bronquial principal permeable. No se identifica foco de condensación ni nódulos sospechosos. Esqueleto torácico sin lesiones traumáticas evidentes. Lesiones focales hepáticas, en contexto de colangiocarcinoma tratamiento.

Impresión:
Examen técnicamente limitado, sin evidencia de trombos en la porción principal ni en ramas segmentarias de la arteria pulmonar. Moderado derrame pleural bilateral, mayor izquierda. Atelectasia lobar parcial inferior izquierda